Tomografía computada de tórax

Hallazgos:
Árbol traqueo-bronquial principal permeable. No se observa imágenes de condensación. Nódulos pulmonares calcificados subpleurales derechos de hasta 3 mm, benignos. Nódulo pulmonar subpleural (imagen 275), con calcificación central de 5 mm en segmento basal lateral de LID, benigno. No se observa nódulos sospechosos. Bandas densas de aspecto cicatricial en língula y lóbulos inferiores, sin cambios. Mínimo enfisema pulmonar. No se observa derrame pleural. Pericardio sin alteraciones. Corazón de tamaño normal. Grandes vasos mediastínicos de trayecto y calibre normales. Aorta con placas de ateroma parcialmente calcificadas. No se observa linfonodos mediastínicos aumentados de tamaño. Linfonodos calcificados hiliares derechos, sin cambios. Esqueleto torácico sin lesiones.

Impresión:
Ateromatosis cálcica aórtica.